Hallazgos:
Tráquea y bronquios principales permeables. Aumento difuso de la densidad del parénquima pulmonar en vidrio esmerilado, que no era evidente en estudio previo, más notorios en lóbulo superior derecho. Artefacto por movimiento respiratorio en las bases pulmonares. Aorta y arteria pulmonar de calibre normal, no observo adenopatías mediastínicas. No hay derrame pleural ni pericárdico. Resto sin variación significativa.

Impresión diagnóstica:
Alteración pulmonar difusa, con vidrio esmerilado como hallazgo predominante, en el contexto clínico plantea como primera posibilidad neumonía por germen oportunista.